Tomografía computada de tórax

Hallazgos:
Tráquea y grandes bronquios permeables, de calibre normal. Pulmones adecuadamente insuflados, sin imágenes de condensación. Cicatriz retráctil en segmento basal posterior del lóbulo inferior izquierdo. La aorta torácica de calibre normal. Arteria pulmonar mide 26 mm en el tronco, permeable, sus ramas principales, sin evidencia de tromboembolismo. Corazón de tamaño normal. No hay derrame pleural ni pericárdico. No se demostró lesiones óseas sospechosas. En las imágenes del abdomen superior se observa cicatrices parenquimatosas corticales en riñón izquierdo, y cálculos calicilares bilaterales. Disminución difusa de la densidad del hígado sugerente de infiltración grasa.

Impresión diagnóstica:
Cicatrices pulmonares parenquimatosas en lóbulo inferior izquierdo. En este estudio no angiográfico no se demostró evidencias de tromboembolismo pulmonar actual. Cicatrices corticales en riñón izquierdo, litiasis renal. Esteatosis hepática.